TC de tórax

Hallazgos:
Tráquea y bronquios permeables, de calibre conservado. Parénquima pulmonar de estructura normal, sin focos de condensación ni nódulos sospechosos. No se observa derrame pleural. Grandes vasos del mediastino de trayecto y calibre conservado. Corazón de tamaño normal. Linfonodos mediastínicos de tamaño normal. No se observan adenopatías supraclaviculares o axilares. Estructura ósea de aspecto normal.

Impresión diagnóstica:
Examen sin hallazgos significativos.